Informe de TC de tórax
Hallazgos: Árbol traqueo bronquial principal permeable. Parénquima pulmonar se observa opacidades centro lobulillares y aumento de la densidad discreto en vidrio esmerilado a nivel del lóbulo superior izquierdo, que pudiera estar en contexto de cambios post actínicos. Bandas parenquimatosas de aspecto atelectásico en lóbulo inferior izquierdo. Aorta y arteria pulmonar de calibre normal. Corazón de tamaño normal. No observo derrame pericárdico. No observo derrame pleural. La pared torácica y axila izquierda se observa una voluminosa masa sólida con centro hipodenso que mide al menos 9 cm, no presentando un plano adiposo de clivaje con los planos musculares intercostal ni pectoral adyacentes.
Impresión: Voluminosa masa con centro necrótico en axila izquierda. Los cambios descritos en el lóbulo superior izquierdo podrían estar en el contexto de cambios post actínicos.